Informe de TC de tórax

Descripción de hallazgos:
Examen técnicamente adecuado, con buena opacificación de la arteria pulmonar y sus ramas. No se observan defectos de llene en el árbol arterial pulmonar compatibles con trombos. En particular la masa pulmonar hiliar izquierda determina compresión de algunas de las ramas de la arteria pulmonar para el lóbulo superior ipsilateral, conservando adecuado flujo hacia distal. Tronco de la arteria pulmonar de 21 mm de diámetro. Cámaras cardiacas de tamaño conservado, con relación VD/VI < 1. Grandes vasos mediastínicos de calibre normal. Adenopatías hiliares bilaterales. Se ha agregado leve derrame pleural izquierdo. Pericardio sin alteraciones. Vía aérea principal permeable. Progresión del compromiso pulmonar metastásico conocido, con crecimiento de los nódulos y masas pulmonares bilaterales, entre los cuales destacan una masa de 47 mm en el segmento lateral del lóbulo medio (previo 44 mm), otra de 49 mm en el segmento basal posterior izquierdo (previo 45 mm), y una masa de base subpleural de 57 mm en el segmento superior del lóbulo inferior izquierdo (previo 47 mm). Se han agregado múltiples nódulos pulmonares bilaterales en todos los lóbulos pulmonares, algunos de los cuales se marginan por opacidades en vidrio esmerilado. Además se han agregado opacidades de relleno alveolar y en vidrio esmerilado en ambas bases pulmonares, algo mayores a derecha. Imagen cistoidea del segmento lingular superior de 13 mm, sin cambios. Esqueleto torácico sin lesiones infiltrativas evidentes. Reservorio de quimioterapia en región pectoral derecha con catéter con extremo distal en vena cava superior.

Impresión:
Estudio sin evidencia de tromboembolismo pulmonar. Signos de progresión del compromiso metastásico pulmonar, agregando numerosos nódulos pulmonares bilaterales, algunos marginados por vidrio esmerilado, hallazgo que puede traducir focos de hemorragia. Han aparecido focos de relleno alveolar y vidrio esmerilado en ambas bases pulmonares, que pueden ser de origen inflamatorio infeccioso o hemorrágicos. Se ha agregado leve derrame pleural izquierdo. Resto sin cambios.